TC de tórax
Hallazgos: Árbol traqueo-bronquial principal permeable. No se identifica imágenes de condensación ni nódulos pulmonares de carácter sospechoso.. Persisten las opacidades pleuroapicales bilaterales. Opacidades en vidrio esmerilado bilateral, de predominio en lóbulos inferiores y en menor cantidad en el lóbulo medio y segmento inferior de la língula asociadas a bronquiectasias, de similar cuantía y distribución que examen previo. Aisladas bronquiolectasias por tracción en el segmento basal posterior del lóbulo inferior izquierdo. No se observa panal. Pericardio sin alteraciones. No se observa derrame pleural. No se identifica linfonodos aumentados de tamaño. Grandes vasos mediastínicos de calibre y trayecto conservados. Corazón de tamaño normal. Esqueleto torácico sin lesiones de aspecto destructivo ni infiltrativo.
Impresión: Signos de enfermedad pulmonar intersticial con fibrosis, con características sugerentes de NSIP, estable.